Antecedentes clínicos:
Neoplasia endometrial año 2017. Vidrio esmerilado en el lóbulo superior derecho en tomografía de julio de 2019.

Descripción de hallazgos:
Tráquea y bronquios permeables de calibre conservado. Parénquima: Sin focos de condensación o nódulos sospechosos. Finas bandas atelectásicas basales. No se observan focos de vidrio esmerilado superiores. Pleura normal. Aorta de trayecto y calibre normal con escasas placas de calcio. Arteria pulmonar de calibre conservado. Corazón: calcificaciones en el anillo de la válvula mitral y escasas calcificaciones en la válvula aórtica. Linfonodos mediastínicos e hiliares de tamaño normal, algunos de ellos calcificados. Esófago: Hernia hiatal por deslizamiento con el fondo gástrico en el tórax. Dada ruptura ósea: Leves cambios degenerativos de columna. Pared torácica: Sin lesiones. Abdomen: Sin hallazgos.

Impresión:
Examen sin hallazgos sospechosos de diseminación torácica. Hernia hiatal.